Descripción de hallazgos:
Árbol tráqueo-bronquial principal permeable. Se observa una pequeña imagen nodular en pared traqueal con extensión endoluminal de 3 mm en borde lateral izquierdo traquea a la altura de T1, presente en estudios previos, sin cambios. Grandes vasos mediastínicos de trayecto y calibre normal. Aumento de tamaño de condensación peribronquial segmento basal posterior y lateral con respecto a estudio anterior, asociándose a bandas atelectásicas basales y subsegmentaria de segmento superior de lóbulo inferior derecho, resolución de condensación basal izquierda. Persisten sin cambios nódulos calcificados asociados a bandas fibróticas en segmento apicoposterior de lóbulo superior izquierdo, sin cambios en nódulo calcificado lingular. No se observa derrame pleural. No se observa linfonodos mediastínicos aumentados de tamaño. Corazón de tamaño normal. Espondilosis dorsolumbar.

Impresión:
Condensaciones basales con patrón migratorio, sospechosos de neumonia organizada, con resolución de la condensación izquierda y aumento a derecha. Nódulos calcificados lóbulo superior sin cambios.